Hallazgos:
Vía aérea central permeable. Pulmones bien expandidos. Han disminuido las opacidades en vidrio esmerilado. Se ha agregado opacidades centrolobulillares, algunas configuradas en arbol en brote, especialmente en lóbulo inferior derecho. Opacidad en banda de aspecto atelectásico en los segmentos basales del lóbulo inferior izquierdo. Corazón y grandes vasos de calibre y trayecto normal. No observo adenopatías mediastínicas. Derrame pleural laminar bilateral.

Impresión:
Disminución de las opacidades pulmonares en vidrio esmerilado. Se han agregado imágenes sugerentes de bronquiolitis de predominio en lóbulo inferior derecho. Atelectasia plana en lóbulo inferior izquierdo. Mínimo derrame pleural bilateral, no evidente en estudio precedente.